Descripción de hallazgos:
Arbol traquebronquial principal permeable. Pulmones bien insuflados. No se observan focos de condensación. Se observan algunas pequeñas bandas atelectásicas subsegmentarias en lóbulo inferior izquierdo. Persisten algunas opacidades en vidrio esmerilado peribroncovasculares a nivel del lóbulo medio. Nódulo calcificado pulmonar izquierdo, sin cambios. No se observa derrame pleural ni neumotórax. Grandes vasos mediastínicos de calibre normal, se observan algunas placas de ateroma calcificado en aorta. Disminución de calibre de la vena yugular interna izquierda y vena subclavia. Corazón de tamaño normal. No se observa derrame pericárdico. Linfonodos mediastínicos de tamaño normal. Pequeña hernia hiatal por deslizamiento y hernia diafragmática de la pared posterior derecha sin complicaciones. Aplastamiento vertebral a nivel de T6, L1 y L3 sin cambios.

Impresión diagnóstica:
Opacidades en vidrio esmerilado en lóbulo medio, inespecíficas. Signos de trombosis crónica yugular y subclavia izquierda con estenosis. Fracturas por aplastamiento. Pequeña hernia hiatal por deslizamiento.